INFORME DE TC DE TÓRAX

HALLAZGOS:
Árbol traqueo-bronquial principal permeable. Pulmones poco insuflados. Bandas atelectásicas bibasales, mayores a izquierda. Focos en vidrio esmerilado parchados en ambos lóbulos inferiores, asociado a opacidades reticulares subpleurales, de aspecto hipoventilatorio. Superficies pleurales y pericardio sin alteraciones. Corazón de tamaño normal. Grandes vasos mediastínicos de trayecto y calibre normales. Tronco de la arteria pulmonar de 27 mm de diametro. Placas parietales calcificadas en aorta y vasos supraaórticos. No se observan linfonodos mediastínicos aumentados de tamaño. Adenopatías hiliares bilaterales de hasta 10 mm, inespecíficas. Esqueleto torácico sin lesiones. Espondilosis dorsal multisegmentaria.

IMPRESIÓN:
Opacidades pulmonares de aspecto hipoventilatorio, atelectasias basales. Ateromatosis aórtica , y coronaria. Adenopatías hiliares, inespecíficas.